Informe de TC de tórax
Descripción de hallazgos: Vía aérea principal permeable. No se observan focos de condensación. Atelectasias subsegmentarias en ambos lóbulos superiores. Se observan tres nódulos ubicados en el LM, LID y LII respectivamente de hasta 4 mm, sin cambios significativos al comparar con estudio del año 2011. Vena cava izquierda persistente que llega al seno coronario, como variante anatómica. Pequeña vena braquiocefálica izquierda Arteria pulmonar de calibre aumentado, presenta un calibre de 31 mm. Origen de la arteria carótida común izquierda se origina del tronco braquiocefálico derecho. Corazón de tamaño conservado. No se observa linfonodos mediastínicos aumentados de tamaño. No se observa derrame pleural. Nódulo parcialmente calcificado de 3 mm. en el lóbulo tiroídeo izquierdo.
Impresión: No se observan hallazgos sospechosos de enfermedad neoplásica. Nódulos pulmonares sin cambios significativos al comparar con el examen del 2011. Aumento leve de calibre del tronco de la arteria pulmonar.